Tomografía computada de tórax

Hallazgos:
Árbol traqueo-bronquial principal permeable. Opacidades en vidrio esmerilado de distribución predominantemente periférica que comprometen todo los lóbulos pulmonares. Se asocian a engrosamiento septal liso, dando el aspecto de empedrado y pequeños focos de condensación en el aspecto posterior del lóbulo superior e inferior derechos. No se identifican nódulos sospechosos mayores de 5 mm. Superficies pleurales y pericardio sin alteraciones. Corazón de tamaño normal. Grandes vasos mediastínicos de trayecto y calibre normales. Linfonodos mediastínicos paratraqueales inferiores de hasta 10 mm de diámetro menor, de aspecto reactivo. Espondilosis dorsal. Esqueleto torácico sin lesiones traumáticas o de aspecto agresivo. Adenomas suprarrenal derecho de 14 mm.

Impresión diagnóstica:
Hallazgos altamente sugerentes de neumonía por COVID-19. Espondilosis dorsal. Adenoma suprarrenal derecho.